TC de tórax
Hallazgos: Tráquea y bronquios principales permeables. No se observa condensaciones ni nódulos pulmonares mayores de 3 mm. Derrame pleural laminar bilateral. Corazón de tamaño normal. Mínima cantidad de líquido pericárdico. Grandes vasos mediastínicos de calibre conservado. El tronco de la arteria pulmonar mide 25 mm. No se identifican linfonodos mediastínicos, hiliares ni cervicales aumentados de tamaño. Esqueleto óseo sin lesiones destructivas.
Impresión: Derrame laminar pleural bilateral y pericárdico.